TC de tórax

Hallazgos:
Paciente en estudio de cáncer de recto. Hallazgos. Adquisición en espiración. Vía aérea principal permeable. Engrosamiento de las paredes bronquiales. No se observa focos de condensación. No se observa nódulos de carácter sospechoso. Patrón de atenuación en mosaico pulmonar bilateral, con áreas de menor calibre de vasos en las zonas hipodensas, en esta adquisición en espiración. No se observa derrame pleural. Grandes vasos mediastínicos permeables y de calibre conservado. Calcificaciones parietales en aorta ascendente. Corazón de tamaño normal. Calcificaciones en arterias coronarias, no se observa derrame pericárdico. Muy pequeña hernia hiatal por deslizamiento. No se identificaron adenopatías. Pequeños nódulos hipodensos tiroideos. Pequeños nódulos calcificados mamarios derechos. Sin lesiones óseas de carácter agresivo.

Impresión diagnóstica:
Sin evidencia de diseminación torácica. Algunos signos que pueden corresponder a bronquiolitis constrictiva. Nódulos tiroideos. Ateromatosis aortocoronaria.